Descripción de hallazgos: Artefacto de movimiento. Vía aérea principal permeable. Engrosamiento bronquial difuso y algunas calcificaciones parietales. No se observan imágenes de condensación ni nódulos mayores de 5 mm. Algunos nódulos calcificados bilaterales. Opacidades lineales irregulares subpleurales de predominio en bases pulmonares, asociado a tenue vidrio esmerilado. Escasas bronquioloectasias por tracción en base pulmonar derecha. Además se observan algunas opacidades micronodulares centrolobulillares mal definidas de predominio periférico. Leve enfisema. Dilatación de la aorta ascendente, que alcanza un calibre de hasta 42 mm. Placas calcificadas aórticas y de vasos supraaórticos. Tronco de la arteria pulmonar mide 28 mm. Corazón aumentado de tamaño. Áreas de reemplazo graso en la región apical de la pared ventricular izquierda. Calcificaciones en vasos coronarios y en el plano de la válvula aórtica. Pericardio sin alteraciones .No se observa derrame pleural. No se observa linfonodos mediastínicos aumentados de tamaño. Se identifican algunos linfonodos axilares aumentados en número y de morfología redondeada, mayores a derecha. Cambios degenerativos en columna dorsal. Hernia hiatal por deslizamiento.
Impresión: Signos inflamatorios bronquiales. Leve reticulado subpleural inespecífico. Cardiomegalia. Depósito graso en pared apical ventricular izquierda, sugerente de un infarto antiguo. Dilatación aneurismática de la aorta ascendente y ateromatosis aortocoronaria. Hernia hiatal.